TC DE TÓRAX
HALLAZGOS: Examen técnicamente adecuado, con buena opacificación de la arteria pulmonar y sus ramas. No se observan defectos de llene en el árbol arterial pulmonar compatibles con trombos. Tronco de la arteria pulmonar de 26 mm de diámetro. Cámaras cardiacas de tamaño conservado, con relación VD/VI < 1. Multiples adenopatías paratraqueales superior e inferior derechas, subaorticas, paraaorticas y subcarinales que miden hasta 12 mm. Superficies pleurales y pericardio sin alteraciones. Árbol traqueo-bronquial principal permeable. Multiples masas y nodulos pulmonares bilaterales, que miden hasta 6 cm., probablemente metástasis. La arteria para el lóbulo medio y segmento anterior el LSI impresionan estar infiltradas por las masas pulmonares. Multiples focos de vidrio esmerilado asociado a engrosamiento septal, de distribución difusa y bilateral. Dispositivo de quimioterapia en el plano subcutaneo del pectoral derecho, con acceso yugular derecho y su extremo en la vena cava superior derecha. Lesion osteolítica de aspecto agresivo del arco posterior de la octava costilla derecha, asociada a una masa de partes blandas.
IMPRESIÓN: Examen sin evidencias de tromboembolismo pulmonar. Focos en parenquimatosos pulmonares en crazy paving, bilaterales y difusos, probablemente de origen infeccioso. Múltiples nódulos y masas pulmonares bilaterales, compatibles con metástasis. Probable compromiso tumoral de la arteria para el lóbulo medio y segmento anterior el LSI. Múltiples Adenopatías mediastínicas e hiliares. Lesión osteolítica de aspecto agresivo del arco posterior de la octava costilla derecha, asociada a una masa de partes blandas.